TC de tórax

Hallazgos:
Indicación: Estenosis aórtica Gatillado: gatillado retrospectivo en torax Fase del ciclo: Fin de sístole Calcificaciones coronarias: leves Calcificación raíz aórtica: Moderada. Calcificación aorta ascendente: Leve. Calcificación arco aórtico: Severa. Calcificación aorta descendente: Leve. Coronarias: De limitada valoración por alta frecuencia cardíaca durante el estudio TCI: Con placas parcialmente calcificada distal que provoca estenosis moderada CD: Parcialmente evaluable, presenta enfermedad difusa severa tercio medio distal DA: No evaluable ACX : No evaluable Válvula aortica: tricúspide calcificación severa de los velos y las comisuras calcificación moderada del anillo, nodulo de calcio protruyente en 3 mm en la insercion del velo izquierdo. Score de calcio de la válvula aórtica de 1560 UA. Anillo valvular aortico: Diámetro menor: 18.8 mm. Diametro mayor: 25.2 mm. Area: 392 mm2. Perímetro: 71.5 mm Senos de valsalva: ancho 28 mm, alto 14 mm Union sinotubular: 24 mm Distancia anillo-TCI : 14 mm Distancia anillo CD : 13 mm Aorta torácica: Aorta ascendente a 4 cm del anillo : 32 mm Arco aórtico: de tres ramas con un diámetro minimo de : 22 mm Aorta descendente con diámetro minimo de : 19 mm Enfermedad ateromatosa difusa, placas parcialmente calcificadas de superficie marcadamente irregular en el arco y el segmento descendente de la aorta torácica, leve estenosis en origen de troncos supraaórticos. Angulación estimada para mejor proyección de trabajo: Oblicua anterior derecha 2°, caudal 19°. Hay hipertrofia exentrica del VI. Cicatriz de infarto de pared inferior basal. No hay trombo apical. Arteria pulmonar: de calibre normal sin defectos de llene proximales Venas pulmonares: 4 venas pulmonares de configuración habitual Pericardio: de espesor normal, sin calcificación ni derrame Moderado derrame pleural bilateral, asociado a atelectasia pasiva de lóbulos inferiores. Árbol traqueobronquial principal permeable. Parénquima pulmonar poco insuflado, presentando opacidades focales en vidrio esmerilado en ambos lóbulos superiores y lóbulo medio, las que no eran visibles en tomografía computada previa del 11 de octubre, persisten engrosamiento de septos interlobulillares y del intersticio axial, y enfisema pulmonar de carácter leve, también persiste atelectasia pasiva de lóbulos inferiores. A petición de médico tratante se realiza reproceso vascular de imágenes de tomografía de abdomen y pelvis del 11 /10/ 2020, apreciando aorta abdominal con ateroma difuso con placas de superficie irregular, estenosis severa de arteria renal izquierda. Corta disección localizada en el segmento infrarenal de la aorta abdominal, estenosis a nivel de bifurcación aortica, donde el lumen efectivo es de 6,5 mm. Ambos ejes íleo femorales permeables, con calcificación moderada, sin tortuosidad significativa. El diámetro mínimo a derecha es de 4 mm e izquierda 5. 5 mm, ambos en segmento ilíaco externo. Enfermedad arterial oclusiva de enfermedades de extremidades inferiores con aspecto de oclusión - Sub oclusión en ambos segmentos femorales superficiales.

Impresión:
Opacidades en vidrio esmerilado en el parénquima pulmonar no evidentes en estudio previo. Signos de edema pulmonar intersticial. Ateromarosis aortoiliaca, accesos iliofemorales de calibre limite a izquierda, inadecuado a derecha. Estenosis severa de arteria renal izquierda. Moderado derrame pleural bilateral. Enfermedad arterial oclusiva de extremidades inferiores.